Informe de TC de tórax
Hallazgos: Tráquea y bronquios: permeables, sin alteraciones. Parénquima: no se observa condensación, banda atelectásica del lóbulo medio. Pleura: derrame laminar derecho. No se observa neumotórax. Vasos mediastínicos: la arteria pulmonar es de calibre aumentado y mide 32 mm. Ateromatosis calcificada del arco aórtico y aorta descendente. Corazón: Severa dilatación del atrio izquierdo, con calcificaciones parietales dispositivo de cierre de la orejuela, efectivo. Dilatación del atrio derecho. Válvula protésica mitral mecánica. Pericardio: sin alteraciones. Esófago: pequeña hernia hiatal. Ganglios: linfonodos mediastínicos levemente aumentados de tamaño, a nivel pretraqueal derecho, presentan calcificaciones. Estructura ósea: fracturas de arcos costales de la séptima, décima y undécima costillas derechas. Espondilosis dorsal. Pared torácica sin alteraciones.
Impresión: Fracturas costales derechas. Cardiomegalia, a expensas de dilatación biatrial. Ateromatosis aortocoronaria. Signos de hipertensión pulmonar.